INFORME DE TC DE TÓRAX

HALLAZGOS:
Árbol traqueobronquial principal permeable. Divertículo traqueal posterolateral derecho. Los pequeños focos de relleno alveolar periférico casi se han resuelto así como también han disminuido las opacidades peribronquiales en vidrio esmerilado de ambos lóbulos inferiores. Persiste el tenue foco en vidrio esmerilado del segmento ápico posterior de lóbulo superior derecho. No han aparecido nuevos focos de condensación ni nódulos sospechosos. El nódulo subpleural de 5 mm en segmento basal anteromedial del lóbulo inferior izquierdo, con aspecto de linfonodo intrapulmonar, no muestra cambios. Superficies pleurales y pericardio sin alteraciones. Corazón de tamaño normal. Aorta torácica de calibre normal. Mínima ateromatosis aórtica. El tronco de la arteria pulmonar mide 30 mm. No se observa linfonodos mediastínicos aumentados de tamaño. Linfonodo hiliar derecho de 11 mm sin cambios. Esqueleto torácico sin lesiones agresivas evidentes. Cambios degenerativos en columna dorsal, sin variación significativa.

IMPRESIÓN:
Resolución de la mayoría de los pequeños focos de condensación y en vidrio esmerilado de lóbulos inferiores. Sólo persiste una tenue opacidad en el lóbulo superior izquierdo. Mínima ateromatosis aórtica. Resto del estudio sin cambios.